Hallazgos:
Tráquea y bronquios principales permeables. El parénquima pulmonar presenta compromiso difuso caracterizado por engrosamiento nodular de los septos interlobulillares lo que no ha variado respecto a control previo. En el segmento apical del lóbulo superior derecho persiste una masa de forma irregular con límites espiculados, que contacta la pleura y mide aproximadamente 3.4 x 1.8 x 2.1 cm. en sus diámetros antero-posterior, transverso y lateral respectivamente. Se han hecho evidentes varios nódulos pulmonares de los cuales miden más de 10 mm. Aquel ubicado en segmento ápico posterior del lóbulo superior izquierdo (10 mm.) y lateral del lóbulo medio (11 mm.). No hay derrame pleural ni pericárdico. No se encontró adenopatías mediastínicas. La arteria pulmonar es de calibre normal al igual que la aorta torácica. Corazón de tamaño conservado sin derrame pericárdico. Los cortes del abdomen superior muestran glándulas suprarrenales de características normales y con colelitiasis. En ventana ósea se advierte varias lesiones escleróticas vertebrales, costales, y en clavícula izquierda.

Impresión:
Control de neoplasia pulmonar diseminada con signos de progresión. Leve mayor tamaño de la lesión principal en lóbulo superior derecho y aparición de nódulos ipsi y contralaterales. Estabilidad de signos de linfangitis carcinomatosa. Múltiples lesiones ósea escleróticas compatibles con implantes secundarios (no disponemos de imágenes en ventana ósea de examen previo). Colelitiasis.